HALLAZGOS:
Aorta ascendente de morfología y calibre normal, con un diámetro máximo de 3.5 cm. Cayado aórtico sin alteración. En el origen de la aorta descendente, se observa un Stent que mide 3.8 cm de longitud aproximadamente, bien posicionado en el área de estenosis luminal, permeable, y que mantiene un lumen de 1.6 cm de diámetro aproximadamente. Pared aórtica de grosor conservado. La aorta descendente distal al stent es de calibre normal. Arteria pulmonar de calibre normal. Corazón de tamaño normal. Engrosamiento de la pared miocárdica del ventrículo izquierdo. Tráquea y bronquios de calibre normal. No se observan focos de condensación ni signos de congestión vascular.

IMPRESIÓN DIAGNÓSTICA:
Control de coartación aórtica tratada.